Informe de TC de tórax

Descripción de hallazgos:
Árbol traqueo-bronquial principal permeable. Pequeños focos redondeados de atenuación en vidrio esmerilado periféricos en segmentos apicoposterior de lóbulo superior izquierdo, basales anteromedial y lateral del lóbulo inferior izquierdo y basal posterior del lóbulo inferior derecho. No se observa condensaciones. Atelectasias subsegmentarias en ambas bases pulmonares. Superficies pleurales y pericardio sin alteraciones. Corazón de tamaño normal. Pequeñas calcificaciones coronarias. Grandes vasos mediastínicos de trayecto y calibre normales. No se observan linfonodos mediastínicos aumentados de tamaño. Cambios degenerativos en columna dorsal. Calcificaciones axilares izquierdas. Cálculos pequeños en ambos senos renales, sin dilatación pielocaliciaria. Pequeñas calcificaciones esplénicas.

Impresión:
Pequeños focos de vidrio esmerilado bilaterales, altamente sugerentes de COVID 19. Nefrolitiasis bilateral no obstructiva.